TC de tórax

Hallazgos:
Estudio limitado por artefacto de movimiento respiratorio. Árbol traqueobronquial principal permeable. Pequeño foco de condensación/aletelectasia periférico en la língula. Nódulo pulmonar sólido de 5 mm en el segmento superior del LID (imagen 161, serie 1). Derrame pleural bilateral de moderada cuantía a izquierda y leve cuantía a derecha. Corazón de tamaño normal. Leve derrame pericárdico. Adenopatías mediastinicas formando conglomerados paratraqueales , prevasculares, subcarinales, paraespinales y retrocrurales (niveles 1, 2R/L, 3A/P, 4R/L, 5, 6, 7, ) de hasta 28 mm. Conglomerados de adenopatías en la axila izquierda , cervicales bajas bilaterales y subclavias a izquierda. Algunas adenopatías presentan aspecto necrótico. Engrosamiento esofágico de aspecto neoplásico de aproximadamente 40 x 63 mm en sus diámetros transversos, que se extiende por sobre la unión gastroesofágica hasta el espacio subcarinal y determina dilatación esofágica proximal, en la que se observa contenido hidroaéreo. No se observan lesiones de aspecto destructivo en el esqueleto torácico. Cambios degenerativos de la columna dorsal.

Impresión:
Múltiples adenopatías mediastínicas, axilares izquierdas y cervicales, de especto neoplasico. Masa de aspecto neoplásico en el esófago distal, asociada a estenosis. Nódulo pulmonar indeterminado. Derrame pleural moderado a izquierda y leve a derecha. Derrame pericárdico leve.